Informe de TC de tórax

Descripción de hallazgos:
Árbol tráqueo bronquial principal permeable. No se observan imágenes de condensación ni nódulos pulmonares. Derrame pleural laminar izquierdo. No se observan linfonodos mediastínicos aumentados de tamaño. Vasos mediastínicos de calibre y tamaño normal. Corazón de tamaño normal. Línea venosa central yugular derecha con extremo distal proyectado en vena cava superior.

Impresión:
Derrame pleural laminar izquierdo.